TC de tórax

Descripción de hallazgos:
Árbol tráqueo bronquial principal permeable. Grandes vasos mediastínicos de calibre normal. Aorta elongada con placas de ateromatosis cálcica. Pulmones adecuadamente insuflados, sin imágenes de condensación. Leve enfisema paraseptal y centro lobulillar de predominio en los lóbulos superiores. No se observa imagen de condensación. Nódulo en relación a la cisura izquierda de 6 mm. Nódulo sólido en el segmento lingular de 3 mm. No se observa linfonodos mediastínicos aumentados de tamaño. No se observa derrame pleural ni neumotórax. Corazón de tamaño normal. No se observa derrame pericárdico. Espondilosis dorsal.

Impresión diagnóstica:
Leve enfisema paraseptal y centrolobulillar. Nódulo en relación a la cisura izquierda y lingular de características benignas. Ateromatosis cálcica aórtica.